Tomografía computada de tórax

Hallazgos:
Árbol tráqueo-bronquial principal permeable. Grandes vasos mediastínicos de trayecto y calibre normal. Pequeño flap de disección en el origen del tronco arterial braquiocefálico que no se extiende por más de 1cm. Pulmones bien insuflados. Banda atelectásica en LSI con disminución del volumen pulmonar, de aspecto secuelar. Nódulo de 4.2 mm en segmento superior del LID sin cambios en relación a TC del año 2008 No se observa derrame pleural. No se observa linfonodos mediastínicos aumentados de tamaño. Corazón de tamaño normal. Calcificaciones parietales aórticas